Tomografía computada de tórax

Descripción de hallazgos:
En el territorio vascular pulmonar no se observan defectos de llene que sugieran tromboembolismo. El tronco de la arteria pulmonar mide 21mm. Corazón de tamaño normal. La relación VD - VI es menor de 1. Aorta y grandes vasos de trayecto y calibre conservado. Linfonodos mediastínicos de tamaño normal. Tráquea y bronquios principales permeables y de calibre conservado. Parénquima pulmonar de estructura normal, sin nódulos ni focos de condensación. No se observan bronquiectasias. Hernia hiatal por deslizamiento con el estómago prácticamente en el tórax.

Impresión:
Sin hallazgos sugerentes de tromboembolismo pulmonar. Hernia hiatal por deslizamiento.